Tomografía computada de tórax
Hallazgos: Adecuado contraste de arteria pulmonar y ramas segmentarias. No se observan defectos de llene sugerentes de trombos. Arteria pulmonar de calibre normal. Aumento de tamaño del ventrículo derecho. No se observa trombos intracavitarios. Árbol tráqueo-bronquial principal permeable. No se observa imágenes de condensación. No se observa derrame pleural ni neumotórax. No se observa linfonodos mediastínicos aumentados de tamaño.
Impresión diagnóstica: Examen sin evidencias de tromboembolismo pulmonar.